Informe de TC de tórax

Descripción de hallazgos:
Arbol traqueo bronquial principal permeable. No se observan imágenes de condensación. Nódulos pulmonares poligonales, adyacentes a la cisura menor de 3 y 5 mm (imagen 166 y 173, serie 1) con aspecto de linfonodos intrapulmonares. Superficies pleurales y pericardio sin alteraciones. No se observa derrame. Corazón de tamaño normal. Grandes vasos mediastínicos de trayecto y calibre conservados. El tronco de la arteria pulmonar mide 27 mm. Adenopatías mediastínicas paratraqueal inferior izquierda y subcarinal de 10 mm de eje menor. No se observan lesiones óseas destructivas.

Impresión:
Adenopatías mediastínicas, inespecíficas. Nódulos pulmonares derechos con aspecto de linfonodo intrapulmonar.